Descripción de hallazgos:
Examen limitado por artefacto de movimiento. Se logra adecuado contraste a nivel de arteria pulmonar y ramas segmentarias. No se observan defectos de llene sugerentes de trombos. Arteria pulmonar a nivel de la bifurcación de calibre normal, mide 18 mm. Restantes vasos mediastínicos de trayecto y calibre normales. Cámaras cardiacas de tamaño normal, sin desviación de septo y con relación VD/VI menor a 1. Árbol tráqueo-bronquial principal permeable. Leve engrosamiento de la pared posterior del bronquio principal derecho y de bronquios segmentarios del lóbulo medio e inferior bilateral. Numerosas imágenes micronodulares con disposición en árbol en brote en el campo pulmonar derecho, mayor en el lóbulo inferior, con un foco de condensación basal posterior ipsilateral. Pequeño foco de condensación basal posterior ipsilateral. Conglomerado de adenopatías subcarinales, que en conjunto miden 20 mm. Pequeñas adenopatías hiliares izquierdas. Adenopatías hiliares derechas. No se observa derrame pleural ni pericárdico. Estructura ósea sin hallazgos de relevancia que consignar.

Impresión:
Focos de condensación bibasales, asociado a compromiso bronquial y bronquiolar bilateral, mayor a derecha, probablemente en contexto infeccioso. Adenopatías hiliares bilaterales y subcarinales, probablemente en el mismo contexto. Examen negativo para tromboembolismo pulmonar.